DESCRIPCIÓN DE HALLAZGOS: Vía aérea principal permeable, con contenido adosado a la pared del bronquio derecho, posiblemente secreciones. Leve engrosamiento bronquial. Enfisema paraseptal sustancial y centroacinar confluente. Opacidad mal delimitada en vidrio esmerilado que compromete fundamentalmente pulmón derecho y engrosamiento septal, especialmente lóbulo medio y lóbulo inferior. En el segmento ápico-posterior del LSI (imagen 106) se identifica nódulo sólido de 16 mm, de contornos espiculados y ubicación periférica, asociado a dilatación bronquiolar. Bandas atelectásicas basales bilaterales, mayor a derecha. Derrame pleural laminar bilateral. Corazón aumentado de tamaño. No se observa derrame pericárdico. Stents (2) en coronaria derecha. Leve dilatación del tronco de la arteria pulmonar, mide 30 mm. Resto de grandes vasos mediastínicos de calibre normal. Ateromatosis aórtica y de vasos supraaórticos. Adenopatía paratraqueal superior derecha de 10 mm. No se observa lesiones óseas destructivas. Fractura antigua del aspecto anterolateral del 4° arco costal izquierdo. Pequeña lesión esclerótica del 4° arco costal derecho, de aspecto no agresivo. Cambios postquirúrgicos de gastrectomía total. Discreta dilatación esofágica. Leve cantidad de líquido peritoneal. Lesión hipodensa renal izquierda de 40 mm.
IMPRESIÓN DIAGNÓSTICA: Nódulo pulmonar sólido en el LSI, de naturaleza indeterminada, se sugiere controlar precozmente (6 semanas) y de persistir considerar sospechoso. Severo enfisema pulmonar. Derrame pleural laminar bilateral. Cardiomegalia. Ateromatosis aórtica y de vasos supraaórticos. Adenopatía mediastínica.